Descripción de hallazgos: Vía aérea principal permeable. No se observa imágenes de condensación. Pequeño nódulo pulmonar en segmento anterior del lóbulo superior derecho de 4 mm. Nódulo calcificado subpleural de 3 mm en segmento superior del lóbulo inferior derecho. No se observa derrame pleural ni neumotórax. Grandes vasos mediastínicos de calibre conservado, con algunas placas de ateroma parcialmente calcificadas parietales aórticas y elongación de los troncos supraaórticos. Corazón de tamaño normal. Calcificaciones en arterias coronarias. Linfonodo paraaórtico inferior derecho de 6 mm. Pequeña hernia hiatal por deslizamiento. Focos escleróticos en ambas cabezas humerales, el mayor de 6 mm a izquierda, inespecíficos.
Impresión: Pequeño nódulo pulmonar derecho de naturaleza indeterminada. Linfonodo periaórtico derecho. Ateromatosis cálcica aórtica y de arterias coronarias.